Hallazgos:
Arbol traqueo-bronquial principal permeable. Parénquima pulmonar sin imágenes de condensación ni nódulos sospechosos. No se observan linfonodos mediastínicos aumentados de tamaño. Corazón de tamaño normal. Pericardio sin alteraciones. Grandes vasos mediastínicos son de trayecto y calibre normales. No se observa derrame pleural. Focos escleróticos en los cuerpos vertebrales y 8° costilla derecha, sin cambios respecto a examen previo.

Impresión diagnóstica:
Examen sin hallazgos sugerentes de diseminación secundaria. Focos escleróticos vertebrales y costales derechos, sin cambios respecto a examen previo.